Hallazgos: Árbol tráqueo-bronquial principal permeable. Grandes vasos mediastínicos de trayecto y calibre normal. Tronco de la arteria pulmonar en el límite normal -alto mide 29 mm. Ateromatosis cálcica aorta torácica, vasos supraaórticos y arterias coronarias. Pulmones bien insuflados, con focos lineales bibasales, compatible con atelectasias subsegmentarias. . Moderado derrame pleural derecho y leve a izquierda. No se observa linfonodos mediastínicos aumentados de tamaño. Corazón aumentado de tamaño. Algunas burbujas aéreas en el plano subcutáneo de la región cervical a derecha. Nódulos tiroideos, de hasta 4 mm.
Impresión: Moderado derrame pleural derecho y leve a izquierda. Ateromatosis cálcica aorta torácica, vasos supraaórticos y arterias coronarias. Cardiomegalia. Nódulos tiroideos.